HALLAZGOS: Vía aérea principal permeable. Engrosamiento bronquial difuso. No se observa imágenes de condensación. Nódulos centrolobulillares bilaterales de predominio apical. Banda pleuroparenquimatosa con algunas calcificaciones en el lóbulo superior derecho asociado a algunas bronquiectasias por tracción, de aspecto residual, sin cambios. Banda atelectásica en segmento posterior del LSD. Mosaico de perfusión bilateral, de predominio a derecha, sin variaciones. Nódulos sólidos en segmento apicoposterior del LSI de 4 y 3 mm (imágenes 53 y 61, respectivamente), sin cambios. Nódulo sólido de 10 mm en segmento anterior del LSD (imagen 77) y de 3 mm en segmento superior del LID (imagen 81), sin cambios significativos. Nódulos calcificados bilaterales, benignos. Micronódulos centrolobulillares en los lóbulos superiores. Superficies pleurales y pericardio sin alteraciones. Corazón de tamaño normal. Grandes vasos mediastínicos de trayecto y calibre normales. Ateromatosis cálcica de aorta ascendente, cayado, descendente y de vasos coronarios. Linfonodos calcificados en el mediastino, sin cambios. No se observa linfonodos hiliares ni mediastínicos aumentados de tamaño. Esqueleto torácico sin lesiones traumáticas ni infiltrativas evidentes.
IMPRESIÓN: Nódulos pulmonares bilaterales, sin cambios. Cambios cicatriciales pleuropulmonares apicales. Signos de enfermedad de la vía aérea pequeña, estables. Ateromatosis cálcica aortocoronaria.